TOMOGRAFÍA COMPUTADA DE TÓRAX

HALLAZGOS:
Vía aérea principal permeable. No se observa focos de condensación ni nódulos pulmonares sospechosos. Superficies pleurales y pericardio sin alteraciones. Corazón de tamaño normal. Grandes vasos mediastínicos de calibre conservado. No hay representación de la vena yugular interna derecha, posiblemente por trombosis crónica. No se identifica linfonodos mediastínicos aumentados de tamaño. Nódulo hipodenso en el lóbulo tiroideo izquierdo, sin variaciones significativas. Esqueleto torácico sin lesiones infiltrativas. Reservorio de quimioterapia supraclavicular derecho, con extremo distal del catéter en vena cava superior.

IMPRESIÓN:
Examen sin evidencia de diseminación torácica de primario conocido.